TC de tórax
Descripción de hallazgos: Árbol tráqueo-bronquial principal permeable. Grandes vasos mediastínicos de trayecto y calibre normales. Pulmones bien insuflados, sin imágenes de condensación. Banda atelectásica en el segmento basal anterior derecho. Nódulo sólido de 4 mm en segmento anterior del lóbulo superior derecho, sin variaciones respecto a examen previo. Pequeños nódulos sólidos subpleurales bilaterales sin cambios. No se observa derrame pleural. No se observa linfonodos mediastínicos aumentados de tamaño. Corazón de tamaño normal.
Impresión diagnóstica: Nódulos pulmonares sin cambios respecto a examen previo.